Tomografía computada de tórax

Antecedentes clínicos de Tu maligno de esófago en control. Se dispone tomografía computada previa del 28 de noviembre del 2017 para comparar. Hallazgos. Tráquea y bronquios de calibre normal, permeables. No se han agregado lesiones nodulares pulmonares ni áreas de condensación. Persiste banda parenquimatosa fibro retráctil en lóbulo inferior izquierdo asociado a bronquiectasias probablemente cicatricial. No se ha agregado derrame pleural. Corazón de tamaño y configuración normales. Arteria pulmonar de calibre normal. Aorta de calibre y trayecto normales. Tronco vasculares supraaórticos permeables. No se identifican adenopatías en mediastino ni axilares. Cambios postquirúrgicos por esofagectomía y gastrectomía con ascenso del intestino delgado hacia el tórax. No se han agregado adenopatías en mediastino. No se observan lesiones óseas destructivas.

Impresión:
Control Ca de esófago operado. Examen sin evidencias de diseminación al tórax. No hay variación respecto del control tomográfico previo.